Antecedentes clínicos: Sepsis severa foco pulmonar. Se pone examen previo para comparar del 24-6-19.
Hallazgos: Vía aérea principal permeable. Tubo traqueal a 25 mm de la carina. Persisten los múltiples focos de condensación bilaterales de predominio en las bases y peribroncovasculares, los que han aumentado respecto a previo en el lóbulo medio, lóbulo inferior derecho y en segmento posterior del lóbulo superior derecho. Moderado enfisema centroacinar bilateral. Persiste el derrame pericárdico moderado - extenso con un espesor global de 20 mm, de discreta menor cuantía. Leve derrame pleural bilateral. Corazón de tamaño normal. Grandes vasos mediastínicos de trayecto conservado. El tronco arteria pulmonar mide 25 mm. Ateromatosis aorto-coronaria y de vasos supra-aórticos. No se observa linfonodos mediastínicos aumentados de tamaño. Acuñamiento de cuerpo vertebral lumbar alto. No se observan lesiones infiltrativas en el esqueleto torácico. Vía venosa yugular derecha con extremo distal en vena cava superior. Sonda enteral cursando por esófago con extremo distal infradiafragmático.